Hallazgos: Árbol traqueo-bronquial principal permeable, con escasas secreciones en tráquea. Leve engrosamiento parietal bronquial difuso. Foco de condensación del lóbulo inferior derecho, de predominio en los segmentos superior y basales posterior y lateral. Opacidades centrolobulillares en vidrio esmerilado en segmento posteriores del LSD y segmento lateral del LM. Escasas opacidades reticulares de predominio en zonas de decúbito, inespecíficas, pueden estar en contexto de pulmón senil. Superficies pleurales y pericardio sin alteraciones. Corazón de tamaño normal. Ateromatosis coronaria. Grandes vasos mediastínicos de trayecto y calibre normales. Ateromatosis aórtica. No se observan linfonodos mediastínicos aumentados de tamaño. Esqueleto torácico sin lesiones infiltrativas. Cambios degenerativos en la columna dorsal.
Impresión: Foco de condensación del lóbulo inferior derecho, compatible con neumonía. Ateromatosis aórtica y coronaria.